TC de tórax

Hallazgos:
Examen limitado por artefacto por movimiento respiratorio. Árbol traqueo-bronquial principal permeable, con algunas secreciones en el lumen de la tráquea e impactación mucosa de la vía aérea distal del lóbulo inferior derecho. Pulmones hipoinsuflados, con ascenso del hemidiafragma izquierdo. Sin focos de condensación. Nódulo sólido de 9 x 6 mm, de bordes regulares, con presencia de algunas calcificaciones gruesas, ubicado en el segmento superior del lóbulo inferior derecho (imagen 233), benigno. Nódulo de 6 mm en el segmento lateral del lóbulo medio (imagen 215, serie 5). Nódulo de 4 mm en el segmento basal posterior del lóbulo inferior derecho (imagen 311, serie 5). Engrosamiento bilateral del intersticio axial y algunas opacidades en vidrio esmerilado perihiliares, que pueden ser de origen congestivo. Leve enfisema pulmonar paraseptal. No se observa derrame pleural ni neumotórax. Superficie pleural y pericardio sin alteraciones. Corazón de tamaño conservado. Calcificaciones del anillo mitral. Placas ateromatosas calcificadas en aorta, vasos supra-aórticos y coronarias. Tronco de la arteria pulmonar aumentado de calibre, mide 33 mm. En la rama arterial pulmonar para el segmento basal anteromedial del lóbulo inferior izquierdo se observa una imagen lineal endoluminal hipodensa. No se observa linfonodos mediastínicos aumentados de tamaño. Esqueleto torácico sin lesiones destructivas. Hernia hiatal por deslizamiento.

Impresión diagnóstica:
Defecto de llene segmentario arterial pulmonar del lóbulo inferior izquierdo, que puede corresponder a tromboembolismo pulmonar o a artefacto por flujo, en este estudio no angiográfico. Pequeños nódulos pulmonares derechos de naturaleza indeterminada. Dilatación del tronco arterial pulmonar. Ateromatosis coronaria, aórtica y de vasos supraaórticos. Hernia hiatal.